Informe de TC de tórax
Descripción de hallazgos: Numerosas lesiones pulmonares bilaterales, sólidas y en vidrio esmerilado, de formas irregulares. Al comparar con examen anterior impresiona leve aumento de tamaño y densidad de algunas de las opacidades pulmonares difusas basales inferiores principalmente a derecha. La lesion solida del vértice izquierdo aumento desde 2,6 x 2,2 cm a 2,7 x 2,6 cm. Árbol tráqueo-bronquial principal permeable. Grandes vasos mediastínicos de trayecto y calibre normal. No se observa derrame pleural. No se observa linfonodos mediastínicos aumentados de tamaño. Corazón de tamaño normal.
Impresión: Control de enfermedad pulmonar neoplásica diseminada. Se observa aumento de tamaño de algunas lesiones pulmonares con respecto a estudio previo .